TC de tórax
Descripción de hallazgos: Árbol tráqueo-bronquial principal permeable. Grandes vasos mediastínicos de trayecto y calibre normal. Pulmones bien insuflados, sin sombras de condensación ni nódulos. Fibrosis y adherencias pleuropulmonar en ambos ápices. No se observa derrame pleural. No se observa linfonodos mediastínicos aumentados de tamaño. Corazón de tamaño normal. Esqueleto toráxico sin alteraciones.
Impresión: Secuelas fibróticas leves en ápices pulmonares.